Antecedentes: EPOC. Tabaquismo detenido.
Hallazgos: Tráquea y bronquios permeables. Leve engrosamiento bronquial bilateral. Enfisema pulmonar moderado a severo bilateral, centrolobulillar, paraseptal y panlobulillar. No se identifican focos de condensación ni nódulos sospechosos. No se observa derrame pleural. Aorta torácica y arteria pulmonar de calibre conservado. Stent en arteria DA Corazón de tamaño normal. No se observan adenopatías hiliares o mediastínicas. Linfonodos cervicales inferiores y axilares normales. Estructura ósea sin lesiones destructivas o infiltrativas.
Impresión diagnóstica: Enfisema pulmonar moderado a severo.